INFORME DE TC DE TÓRAX

DESCRIPCIÓN DE HALLAZGOS:
Adecuado contraste de la arteria pulmonar y sus ramas. Artefacto por movimiento cardíaco. No se observa defectos de llene sugerentes de trombos. Tronco arterial pulmonar de calibre normal. Corazón de tamaño normal, no se observa derrame pericárdico. Aorta torácica permeable y de calibre normal. No se observa adenopatías. Leve derrame pleural bilateral, mayor a izquierda. Atelectasia parcial de los lóbulos inferiores. Vía aérea principal permeable. No se observa focos de condensación ni nódulos de carácter sospechoso. Esqueleto torácico sin lesiones destructivas. Clips quirúrgicos en el seno renal izquierdo. Leve cantidad líquido libre peritoneal izquierdo y neumoperitoneo. Aumento de tamaño difuso de la glándula tiroides.

IMPRESIÓN DIAGNÓSTICA:
Sin evidencias de tromboembolismo pulmonar. Leve derrame pleural bilateral. Neumoperitoneo y líquido libre peritoneal, en contexto postquirúrgico. Bocio difuso.